Informe de TC de tórax

Hallazgos:
Árbol traqueo-bronquial principal permeable. Pulmones adecuadamente insuflados. No se observan imágenes de condensación. Tenues opacidades en vidrio esmerilado y reticulares subpleurales en el aspecto anterior del lóbulo superior derecho y lóbulo medio, de aspecto post actínico. Pequeño nódulo sólido de 5 mm en el lóbulo superior izquierdo, sin cambios respecto estudio de abril de 2018. En estudio disponible de noviembre de 2015 correspondía a un nódulo de morfología sospechosa de 12 mm (imagen 137). Nódulo de 3 mm en lóbulo inferior derecho (imagen 149), sin cambios. No se han agregado nuevos nódulos pulmonares de aspecto sospechoso. Engrosamiento pleuroapical bilateral de aspecto residual, sin cambios. No se observa derrame pleural. Pericardio sin alteraciones. Corazón de tamaño normal. Estructuras vasculares del mediastino de calibre y trayecto normal. Esqueleto torácico sin lesiones de aspecto destructivo ni infiltrativo evidentes. Cambios postquirúrgicos de mastectomía derecha y resección ganglionar axilar. No se identifican linfonodos axilares aumentados de tamaño.

Impresión:
Pequeños nódulos pulmonares estables respecto a estudio de abril de 2018. Cambios postquirúrgicos de mastectomía derecha con resección ganglionar.